TC de tórax
Hallazgos: En ambos pulmones se observa opacidades de contornos mal definidos, de distribución peribronquial, la mayoría asociadas a dilatación de las estructuras bronquiales. Algunas de ellas no presentan cambios significativos con respecto a tomografía previa y otras han disminuido de tamaño. Se observa corchetes metálicos en zonas de biopsia quirúrgica en el lóbulo superior derecho. El segmento basal posterior del lóbulo inferior izquierdo se observa un pequeño nódulo calcificado. También se observa formación quística de 8 mm de diámetro de paredes finas y contenido aéreo en el segmento basal lateral del lóbulo inferior izquierdo. No observo linfonodos mediastínicos aumentados de tamaño. Ateromatosis calcificadas en las paredes aórticas. Linfonodo paratraqueal superior derecho calcificado. El tronco de la arteria pulmonar se observa de calibre normal. Cámaras cardiacas de tamaño normal. No se observa derrame pericárdico.
Impresión diagnóstica: Opacidades pulmonares de tipo nodular y distribución peribronquiolar. Su aspecto no es sugerente de NSIP. Considerar dentro de los diagnósticos diferenciales desorden linfoproliferativo o variedad broncocéntrica de neumonia organizada.